TC de tórax
Hallazgos: Tráquea y bronquios principales permeables. Estructuras mediastínicas de trayecto y calibre normal. No se observa linfonodos mediastínicos aumentados de tamaño. El nódulo subsolido paracisural del lóbulo superior izquierdo de 8 mm no presenta cambios (imagen 140 Persisten las imágenes de impactación mucosa en bronquios subsegmentarios, más evidentes en lóbulo superior e inferior derecho. Escasas imágenes de enfisema centrolobulillar. Condensación con componente atelectásico en el lóbulo medio asociado a bronquiectasias. Leve dilatación de la aorta ascendente, sin cambios ( 40 mm).
Impresión diagnóstica: Nódulo sub sólido pulmonar izquierdo sin cambios. Enfermedad de la vía aérea caracterizada por impactación mucosa de bronquios subsegmentarios y bronquiectasias en lóbulo medio. Condensación con componente atelectásico del lóbulo medio. Leve dilatación de aorta ascendente, estables.